TC de tórax

Descripción de hallazgos:
Árbol tráqueo-bronquial principal permeable. Grandes vasos mediastínicos de trayecto y calibre normal. Pulmones bien insuflados, opacidades parcheadas en vidrio esmerilado de predominio en lóbulos superiores, inespecíficas. Enfisema paraseptal de predominio apical derecho. Nódulo de 2 mm en segmento apicoposterior de de LSI, sin cambios. Nódulos subpleurales de aspecto benigno. No se observa derrame pleural. No se observa linfonodos mediastínicos aumentados de tamaño. Corazón de tamaño normal. Nódulo en lóbulo tiroideo izquierdo de 12 mm a Cambios post quirúrgicos en esófago distal.

Impresión:
Nódulo pulmonar de naturaleza indeterminada, sin cambio respecto a estudio previo. Enfisema pulmonar leve. Nódulo tiroideo.